Informe de TC de tórax
Hallazgos: Árbol traqueo-bronquial principal permeable. Leve engrosamiento bronquial. Pulmones sin imágenes de condensación ni nódulos sospechosos. Bandas parenquimatosas gruesas bilaterales subpleurales de predominio basal. No se observa derrame pleural. Placas pleurales pequeñas no calcificadas bilaterales, con compromiso de la pleura diafragmática bilateral. Corazón de tamaño normal. No se observa derrame pericárdico. Grandes vasos mediastínicos de trayecto y calibre normales. Algunas placas ateromatosas calcificadas en aorta y vasos supraaórticos. No se observan adenopatías mediastínicas. Esqueleto torácico sin evidencia de lesiones traumáticas ni destructivas, con extensos cambios degenerativos multisegmentarios. Pequeña hernia hiatal por deslizamiento. Quiste renal izquierdo exofítico de 12 mm.
Impresión: Hallazgos compatibles con enfermedad pleuropulmonar relacionada a asbesto. Ateromatosis aórtica y de vasos supraaórticos. Pequeña hernia hiatal.